TC DE TÓRAX
HALLAZGOS: Examen limitado por artefacto de movimiento respiratorio. Vía aérea principal permeable. No se identifica imágenes de condensación ni nódulos sospechosos. Pequeño lóculo de derrame pleural en relación a la cisura horizontal de 25 mm de extensión. Grandes vasos mediastínicos de calibre y trayecto conservados. Corazón de tamaño normal. Derrame pericárdico laminar. No se reconoce adenopatías mediastínicas. Esqueleto sin lesiones traumáticas ni infiltrativas. Imagen ovalada de bordes bien definidos con densidad de tejido adiposo de 23 mm ubicado el espesor del músculo supraespinoso derecho.
IMPRESIÓN: Pequeño lóculo de derrame pleural en relación a la cisura horizontal. Derrame pericárdico laminar. Nódulo en el espesor del músculo supraespinoso derecho, de estirpe lipomatosa.